Tomografía computada de tórax

Hallazgos:
Árbol traqueo bronquial principal permeable. Grandes vasos mediastínicos y principales ramas de calibre y trayecto conservado. Se observa algunas calcificaciones parietales a nivel del arco aórtico y aorta descendente. Cámaras cardíacas de amplitud conservada. No se observan linfonodos aumentados de tamaño a nivel mediastínico ni hiliar. A nivel del segmento medial del lóbulo medio se observa un foco de condensación, asociado a bronquiectasias y densidades nodulares centrolobulillares. En segmento posterior del lóbulo superior derecho se observa compromiso con patrón de árbol en brote y opacidades nodulares centrolobulillares. Se identifica varios nodulos pulmonares (al menos 14) distribuidos en ambos pulmones. Los de mayor tamaño se ubican en el segmento basal lateral izquierdo, de 6 mm de diámetro y segmento superior y basal lateral del lobulo inferior derecho, de 5 y 4 mm de diámetro respectivamente. No se observa derrame pleural ni neumotorax Como hallazgo se observa un nódulo hipodenso de 6 mm de diámetro en el lóbulo tiroideo derecho.

Impresión:
Hallazgos descritos en lobulo medio y segmento posterior de lobulo superior derecho compatible con proceso infeccioso. Se sugiere descartar la posibilidad de infección por MAC. Nódulos pulmonares de aspecto indeterminado Nódulo en lóbulo tiroideo derecho.